Informe de TC de tórax

Hallazgos:
Tráquea y bronquios principales permeables. Pulmones adecuadamente insuflados, sin imagen de consolidación o nódulos pulmonares sospechosos. Las superficies pleurales, y el pericardio no muestran alteraciones. Corazón y grandes vasos mediastino de calibre y trayecto normal, no hay adenopatías mediastínicas. No se demostró lesiones óseas destructivas.

Impresión:
Sin evidencia de diseminación torácica.